Informe de TC de tórax

Descripción de hallazgos:
Examen limitado por artefacto de movimiento hacia las bases, especialmente a derecha. Buena opacificación de la arteria pulmonar y sus ramas principales, sin observar defectos de llenes compatibles con trombos. Tronco de la arteria pulmonar de 28 mm de diámetro. Aorta de calibre normal con ateromatosis parcialmente calcificada Corazón aumentado de tamaño a expensas de de ambas aurículas. Adecuada relación VD/VI < 1. Sin derrame pericárdico. Adenopatías paratraqueales inferiores derechas y subaórtica de hasta 17 mm. Vía aérea central permeable. Focos de condensación y vidrio esmerilado periféricos en lóbulo medio, língula y segmentos basales del lóbulo inferior derecho. Se asocia a disminución de volumen del lobulo medio. Trazas de enfisema centroacinar. No identifico derrame pleural ni neumotórax. Esqueleto torácico sin lesiones de aspecto agresivo.

Impresión diagnóstica:
Sin evidencias de tromboembolismo pulmonar. Neumonía con patrón altamente sugerente de COVID-19. Trazas de enfisema centroacinar. Adenopatías mediastínicas. Ateromatosis aórtica.